Tomografía computada de tórax
Descripción de hallazgos: Árbol tráqueo-bronquial principal permeable. Grandes vasos mediastínicos de trayecto y calibre normal. Ateromatosis aórtica. Pulmones bien insuflados, sin imágenes de condensación. Nódulo de 6 mm en segmento basal lateral de LID (imagen 149). Pequeños nódulos calcificados bilaterales. Densidades irregulares de aspecto residual en ambos ápices pulmonares. No se observa derrame pleural. No se observa linfonodos mediastínicos aumentados de tamaño. Corazón de tamaño normal. Nodulo tiroideo izquierdo de 11 mm con centro hipodenso.
Impresión: Nódulo pulmonar derecho de naturaleza indeterminada. Nodulo tiroideo Ateromatosis aórtica.